TC de tórax

Descripción de hallazgos:
Árbol tráqueo-bronquial principal permeable. No se observan imágenes de condensación. Nódulos sólidos de 6 mm en el segmento basal posterior del LII (imagen 236), de 5 mm en segmento basal lateral del LID (imagen 211) y dos de 3 mm en el segmento anterior del LSI (imagen 195) basal anterior del LID (imagen 256). Superficies pleurales y pericardio sin alteraciones. Corazón de tamaño normal. Grandes vasos mediastínicos de trayecto y calibre normales. No se observa linfonodos mediastínicos aumentados de tamaño. No se identifican lesiones de carácter agresivo en el esqueleto torácico. Desviación escoliótica y cambios degenerativos de la columna dorsal.

Impresión:
Nódulos pulmonares bilaterales, de naturaleza indeterminada. Dado los antecedentes se sugiere controlar con TC en 3-6 meses.